Descripción de hallazgos: Tráquea y bronquios principales permeables. No se identifican focos de condensación ni nódulos pulmonares sospechosos. Corazón de tamaño normal. Superficies pleurales y pericardio sin alteraciones. Grandes vasos mediastínicos de calibre y trayecto normal. Tronco de la arteria pulmonar de 20 mm. Linfonodos mediastínicos menores de 10 mm, de morfología normal. Linfodos paraesofágico de hasta 5 mm. Esqueleto torácico sin lesiones de aspecto agresivo. Imagen esclerótica en el sexto arco costal posterior derecho, con densidad mayor a 1100 UH, que por sus características impresiona corresponder a un foco de enostosis. Pequeña hernia hiatal por deslizamiento. Aumento de tamaño del lóbulo tiroideo derecho.
Impresión diagnóstica: Estudio torácico sin hallazgos patológicos significativos. Hernia hiatal.